TOMOGRAFÍA COMPUTADA DE TÓRAX
HALLAZGOS: Árbol traqueo-bronquial principal permeable. Nódulo pulmonar de 4mm en segmento lingular inferior, subpleural (img 97), no visualizado en estudio previo, de aspecto indeterminado. Resto de los nódulos pulmonares subpleurales y micronódulos perilinfáticos sin cambios. Superficies pleurales y pericardio sin alteraciones. Corazón de tamaño normal. Grandes vasos mediastínicos de trayecto y calibre normales. El tronco de la arteria pulmonar mide 23 mm y la aorta ascendente mide 32mm. No se observan linfonodos mediastínicos mayores a 10 mm. Reservorio de quimioterapia derecho con extremo distal en VCS. Esqueleto torácico sin lesiones destructivas.
IMPRESIÓN: Nódulo pulmonar de naturaleza indeterminada. Nódulos pulmonares subpleurales y micronódulos perilinfáticos sin cambios.